TC de tórax

Hallazgos:
Reservorio de quimioterapia en región pectoral izquierda con extremo distal ubicado en vena cava superior. Tráquea y bronquios principales permeables. Engrosamiento bronquial difuso. Persisten sin cambios los nódulos pulmonares en segmentos lateral del lóbulo medio (imagen 129) y anteromedial del lóbulo inferior izquierdo (imagen 161). Opacidad nodular apical derecha (imagen 57), con el aspecto de un linfonodo intrapulmonar. No han aparecido nuevos nódulos. Lesión quística aérea de pared fina en segmento apical del lóbulo superior derecho, sin cambios (imagen 53). Engrosamiento septal subpleural y bandas retráctiles parenquimatosas en lóbulos medio, superior izquierdo e inferior derecho, de aspecto post actínico, sin variación. No se observa derrame pleural. Pericardio sin alteraciones. Adenopatía paraesofágica izquierda sin cambios de tamaño. Las pequeñas adenopatías en cadenas mamarias bilaterales de hasta 4 mm, tampoco muestran variación significativa de su tamaño. Corazón de tamaño normal. Grandes vasos mediastínicos de calibre normal y permeables.. Ateromatosis aórtica parcialmente calcificada. Esqueleto torácico sin lesiones infiltrativas ni traumáticas evidentes. Cambios postquirúrgicos de mastectomía derecha.

Impresión diagnóstica:
Nódulos pulmonares indeterminados, estables. Pequeñas adenopatías paraesofágica y en cadenas mamarias internas, sin cambios. Cambios pulmonares de aspecto post actínicos, sin variación significativa. Resto del estudio sin nuevos hallazgos relevantes.